Tomografía computada de tórax
Descripción de hallazgos: Vía aérea principal permeable. No se observan focos de condensación. Nódulo sólido adosado a la pleura de 4 mm en el segmento basal posterior del lóbulo inferior izquierdo. No se observan otros nódulos de aspecto sospechoso ni tampoco mayores a 4 mm. Leves cambios actínicos en el pulmón derecho. Quiste del espacio aéreo aislado en el segmento basal lateral del LID. Superficies pericárdica y pleural sin alteraciones. Grandes vasos mediastínicos de trayecto y calibre conservados. Corazón de tamaño normal. No existen adenopatías mediastínicas ni hiliares. Cambios quirúrgicos en la región mamaria y axilar derecha. Esqueleto óseo sin lesiones destructivas. Cambios degenerativos de la columna dorsal destacando áreas de esclerosis en las plataformas ántero-superiores y ántero-inferiores de los cuerpos dorsales medios. Además, existe una fractura por aplastamiento del cuerpo vertebral T12 caracterizada por acuñamiento de su plataforma superior.
Impresión: Examen sin hallazgos sugerentes de enfermedad neoplásica o diseminación secundaria. Fractura por aplastamiento del cuerpo vertebral T12, sin elementos de malignidad.